TOMOGRAFÍA COMPUTADA DE TÓRAX
HALLAZGOS: Artefacto por movimiento y adquisición en espiración, que disminuye la calidad de imagen. Vía aérea principal permeable. No se observa focos de condensación. Persiste atelectasia de gran parte del lóbulo medio y lóbulo inferior derecho de similar cuantía. Bandas atelectásicas basales izquierdas. No se observa nódulos de carácter sospechoso. No se observa derrame pleural. Grandes vasos mediastínicos de calibre conservado. Calcificaciones parietales aórticas y los troncos supraaórticos. Corazón de tamaño normal con calcificaciones coronarias, en el plano valvular aórtico y en el anillo mitral. No se observa derrame pericárdico. Linfonodo prevascular derecho de 13 mm. Reservorio de quimioterapia pectoral izquierdo, con extremo de catéter insinuado en vena cava superior. No se observa lesiones óseas destructivas.
IMPRESIÓN: Atelectasia de lóbulo medio y lóbulo inferior derecho, sin cambios significativos. Ateromatosis aortocoronaria. Adenopatía prevascular derecha, inespecífica.